Tomografía computada de tórax

Descripción de hallazgos:
Examen técnicamente adecuado, con buena opacificación de la arteria pulmonar y sus ramas. No se observan defectos de llene en el árbol arterial pulmonar compatibles con trombos. Tronco de la arteria pulmonar de 26 mm de diámetro. Relación VD/VI < 1. Ambos valores en rango normal. Grandes vasos mediastínicos sin alteraciones. No se observan linfonodos mediastínicos aumentados de tamaño. Corazón aumentado de tamaño. Moderado a severo derrame pericárdico No se observa derrame pleural. Árbol traqueo-bronquial principal permeable. Pulmones insuflados, sin imágenes de condensación ni nódulos mayores a 3 mm. Atelectasias subsegmentarias bibasales. Esqueleto torácico sin lesiones. Suturas de esternotomía continuos, sin colecciones adyacentes. Prótesis de reemplazo valvular aórtico y mitrálico.

Impresión:
Examen sin evidencias de tromboembolismo pulmonar. Moderado a severo derrame pericardico. Cardiomegalia. Atelectasias subsegmentarias bibasales.